Informe de TC de tórax
Descripción de hallazgos: Tráquea y bronquios principales permeables. Pulmones bien insuflados, no se observan imágenes de condensación. Numerosos nódulos sólidos bilaterales el mayor de 6 mm en el segmento basal y posterior del lóbulo inferior izquierdo. No se observa derrame pleural. Corazón de tamaño normal. Pericardio sin alteraciones. Grandes vasos mediastínicos de trayecto y calibre normal. Adenopatia prevascular aislada anterior al tronco de arteria pulmonar, de 10 mm. Esqueleto sin lesiones destructivas.
Impresión: Nódulos pulmonares bilaterales de naturaleza indeterminada. Adenopatia mediastínica airlada.